Informe de TC de tórax
Hallazgos: Aorta de calibre normal, permeable, elongada, con múltiples placas de ateroma calcificadas en su pared. No se observan imágenes sugerentes de disección, hematomas intramurales o ulceras penetrantes. Ateromatosis de la porción visible de la aorta torácica y del origen de sus ramas visibles Arteria pulmonar permeable, de calibre normal, sin defectos de llenado sugerentes de tromboembolismo pulmonar. Aumento de tamaño cardiaco. Escasas calcificaciones en relación a válvula aórtica. No se observa linfonodos mediastínicos aumentados de tamaño. Hay aumento del número de ellos a nivel precarinal. Traquea y bronquios principales permeables. Pulmones bien insuflados. No se observan focos de condensación. En la base pulmonar derecha se observa fina banda atelectásica. En ambas bases pulmonares se identifica dos nódulos de 4 y 5 mm a derecha e izquierda respectivamente. No se observa derrame pleural ni pericardico. Hígado, vía biliar, riñones, bazo, páncreas y glándulas suprarrenales, sin alteraciones. Vesícula biliar parcialmente distendida, de pared levemente engrosada y con edema perivesicular.
Impresión diagnóstica: Examen sin evidencias de sindrome aortico agudo. Extensa ateromatosis aortica toracica y de la porciòn visible de aorta toràcica. Cardiomegalia. Dos nodulos pulmonares de aspecto indeterminado, que se sugiere correlacionar con antecedentes y controlar. Leve engrosamiento de la pared vesicular asociado a escaso edema perivesicular que sugiere evaluadar en forma dirigida.